Hallazgos:
Árbol traqueo-bronquial principal permeable. Disminución de volumen de lóbulo inferior derecho. Bandas atelectásicas en ambas bases pulmonares. Masa peribronquial derecha de contornos bien definidos y de centro hipodenso de 31 x 28 mm en sus ejes máximos axiales, que comprime el bronquio y la arteria segmentaria para el lóbulo medio, generando atelectasia parcial hacia distal de este. Múltiples nódulos pulmonares de distribución aleatoria, que miden entre 5 mm y 17 mm, con centro hipodenso. Los de mayor tamaño en la língula (17 mm) y en el segmento basal posterior del lóbulo inferior derecho (16 mm). Derrame pleural leve derecho, sin signos de loculación. Corazón de tamaño normal. Pericardio sin alteraciones. Grandes vasos mediastínicos de trayecto y calibre normales. Adenopatía hiliar derecha de 17 mm, y subcarinal de 28 mm, con centro hipodenso. Linfonodo mamario derecho levemente aumentado de tamaño. Leve fibromatosis dorsal bilateral. Cambios degenerativos de columna dorsal. Nódulo hiperdenso en el músculo infraespinoso izquierdo de 13 mm que no estaba presente previamente.

Impresión diagnóstica:
Masa peribronquial derecha y múltiples nódulos de distribución aleatoria, de aspecto metastásico. Adenopatía subcarinal e hiliar derecha. Derrame pleural derecho leve. Nódulo del músculo infraespinoso izquierdo de aspecto secundario.